Tomografía computada de tórax
Hallazgos: Árbol traqueo bronquial principal permeable. Calcificación difusa de las paredes bronquiales. Tubo endotraqueal ubicado a 28 mm de la carina. Derrame pleural bibasal mayor a derecha, que determina atelectasias pasivas de ambos lóbulos inferiores, medio y parcial del LSD. En este estudio no contrastado no se demostró nódulos pleurales ni masas pulmonares. Nódulo sólido de 5 mm en el segmento apical del lóbulo superior izquierdo (imagen 29). Corazón severamente aumentado de tamaño a expensas de ambas aurículas. Calcificaciones coronarias. Mínima cantidad de líquido pericárdico. Grandes vasos mediastínicos de calibre y trayecto normales. Ateromatosis cálcica aórtica y de vasos supra aórticos. No se observan linfonodos mediastínicos aumentados de tamaño. Catéter venoso central yugular derecho con extremo distal en vena cava superior. Sonda enteral con extremo distal en estómago. Esqueleto toráxico sin evidencia de lesión ósea traumática ni destructiva. La pared torácica inferior derecha se observa un aumento de volumen mal delimitado con densidad de liquido, probablemente seroma. Edema generalizado del tejido celular subcutáneo y tejido adiposo mediastínico.
Impresión: Cardiomegalia severa con crecimiento bi auricular. Derrame pleural bilateral asociada a atelectasias pasivas. Nódulo pulmonar indeterminado en LSI. Ateromatosis cálcica aorto-coronaria .